Informe de TC de tórax
Hallazgos: Engrosamiento bronquial bilateral con impactación mucosa central y periférica en las regiones inferiores asociado a leve dilatación bronquial. Atelectasia y condensación de aspecto cicatricial en ambos lóbulos superiores con bronquiectasias en el espesor de estas, mayor a izquierda, que muestra un límite neto en sentido craneocaudal. No hay signos de invasión de la pared torácica, mediastino o parénquima adyacente. Pequeño foco de relleno alveolar en el segmento basal anterior del lóbulo inferior derecho, lóbulo medio y língula. No se observa derrame pleural. Dos nódulos calcificados en LII el mayor de ellos mide 5 mm. No se observan nódulos sospechosos. Cambios post-quirúrgicos de ascenso gástrico a nivel torácico, con aparente modificación tubular de éste, con sutura metálica continua. No se observan engrosamientos patológicos. Grandes vasos mediastínicos de trayecto y calibre normal. Ateromatosis arco aórtico. No se observa linfonodos mediastínicos aumentados de tamaño. No se observan masas en el mediastino. Corazón de tamaño normal.
Impresión: Opacidades en ambos lóbulos superiores de aspecto fibrótico, que impresiona corresponder a secuela actínica. Signos inflamatorios bronquiales y leves bronquiectasias basales. Pequeño focos condensación en lóbulo medio, lingular y lóbulo inferior derecho que pueden corresponder a lesiones fibrosas o inflamatorias. Ateromatosis aórtica.